Hallazgos:
Árbol traqueo-bronquial principal permeable. Pulmones sin imágenes de condensación. No han variado en tamaño los nódulos descritos en el estudio previo, en particular el de mayor tamaño en el lóbulo medio, mide 5 mm (imagen 164). No han aparecido nuevos nódulos. Leve retículo bibasal subpleural, sin cambios. Superficies pleurales y pericardio sin alteraciones. Corazón de tamaño normal. Placas ateromatosas calcificadas en el arco aórtico. Grandes vasos mediastínicos de trayecto y calibre normales. No se observan linfonodos mediastínicos aumentados de tamaño. Esqueleto torácico sin lesiones.

Impresión:
Nódulos pulmonares sin cambios respecto a estudio previo. Leve retículo pulmonar subpleural bibasal, sin cambios. Ateromatosis aórtica.